INFORME DE TC DE TÓRAX
HALLAZGOS: Árbol traqueo-bronquial principal permeable, con algunas secreciones traqueales. Derrame pleural bilateral moderado a derecha, asociado a atelectasia completa del lóbulo inferior derecho y parcial del LM. El derrame pleural izquierdo es de leve cuantía, con atelectasias pasivas y algunas imágenes densas en la base pleural, de aspecto hemático, de mayor magnitud que en estudio previo. No se identifica foco de condensación categórico, neumotórax ni nódulos mayores de 6 mm. Corazón aumentado de tamaño. Extensa ateromatosis coronaria. Persiste el moderado derrame pericárdico, sin cambios significativos. Aorta de calibre normal con placas calcificadas. No se observan linfonodos mediastínicos aumentados de tamaño. Esqueleto torácico infiltrativas evidentes. Catéter venoso derecho con extremo distal en aurícula derecha.
IMPRESIÓN: Derrame pleural bilateral moderado a derecha y leve a izquierda donde presenta componente hemático, de mayor magnitud que en estudio previo. Derrame pericárdico sin cambios significativos. Ateromatosis a aortocoronaria.